Informe de TC de tórax

Descripción de hallazgos:
Tráquea y bronquios fuentes permeables. Quiste pulmonar en el segmento anterior del lóbulo superior izquierdo, que mide 17 mm, inespecífico. No se observa condensación, nódulos ni derrame pleural. Adenopatías en el tejido adiposo epipericárdico derecho e izquierdo, que miden 9 y 7 mm, respectivamente. No se observa otros linfonodos mediastínicos mayores de 10 mm. Corazón de tamaño normal. Sin derrame pericárdico. Grandes vasos mediastínicos de calibre y trayecto conservados. No se observa lesiones óseas destructivas. Cambios degenerativos de columna vertebral dorsal. Secuelas de fractura a nivel 4 a 6 costillas derechas.

Impresión:
Pequeñas adenopatías paracardíacas.